Hallazgos: Arbol tráqueo bronquial principal permeable. Se observa aumento de tamaño de la masa del lóbulo superior derecho descrita en examen previo, la que actualmente mide 44 mm en su diámetro mayor (diámetro previo de 25 mm.), la que presenta bordes espiculados, contacta la pleura mediastínica, determina algún grado de retracción de la superficie pleural anterior adyacente y engloba y amputa el bronquio subsegmentario apical. Nódulos sólidos pulmonares bilaterales, el mayor de 15 mm en el lóbulo superior izquierdo, los que no han variado significativamente de tamaño respecto a examen previo. Se observan numerosos nódulos pulmonares calcificados con distribución preferente en lóbulos superiores y segmentos posteriores. Enfisema pulmonar centro-lobulillar y paraseptal bilateral, de similar extensión que en estudio previo. Densidades lineales con distorsión de la arquitectura pulmonar en ambos lóbulos superiores y en el lóbulo inferior izquierdo, de aspecto cicatricial, sin cambios significativos. Adenopatías hiliares bilaterales, sin cambios. Grandes vasos mediastínicos de trayecto normal. Aorta ascendente mide 41 mm. de diámetro, observando algunas placas ateromatosas cálcicas y otras hipodensas en arco aórtico y aorta descendente. Arteria pulmonar de calibre normal. Placas ateromatosas cálcicas en arterias coronarias. Corazón de tamaño en el límite normal superior. No se observa derrame pericárdico. No se observa derrame pleural ni neumotórax. Esqueleto torácico sin lesiones.
Impresión: Masa pulmonar espiculada del lóbulo superior derecho, de aspecto neoplásico, de mayor tamaño que en estudio previo. Nódulos pulmonares sólidos bilaterales, sin cambios significativos. Numerosos nódulos calcificados que por su distribución pudieran estar en el contexto de una Neumoconiosis. Enfisema pulmonar estable. Adenopatías hiliares bilaterales sin cambios.